Informe de TC de tórax
Descripción de hallazgos: Árbol traqueo-bronquial principal permeable, con engrosamiento parietal bronquial difuso, algunas impactaciones mucosas y leve dilatación bronquial en el segmento medial del lóbulo medio y basal posterior del LID. Pulmones adecuadamente insuflados, sin imágenes de condensación. Nódulo de 5 mm en la cisura mayor izquierda, poligonal, sugerente de linfonodo intrapulmonar (imagen 198). No se observan nódulos sospechosos. Atelectasias subsegmentarias basales bilaterales. Superficies pleurales y pericardio sin alteraciones. Corazón aumentado de tamaño. Calcificaciones coronarias. Grandes vasos mediastínicos de trayecto y calibre normales. No se observan linfonodos mediastínicos ni axilares aumentados de tamaño. Cambios degenerativos en columna dorsal. Fracturas consolidadas de arcos costales bilaterales. Cálculos calcificados en el bacinete.
Impresión diagnóstica: Cambios de aspecto inflamatorio de la vía aérea. Cardiomegalia. Ateromatosis coronaria. Colelitiasis.